DESCRIPCIÓN DE HALLAZGOS: Examen técnicamente adecuado, con buena opacificación de la arteria pulmonar y sus ramas. No se observan defectos de llene en el árbol arterial pulmonar compatibles con trombos. Tronco de la arteria pulmonar de 26 mm de diámetro. Cámaras cardiacas de tamaño conservado, con relación VD/VI < 1. Grandes vasos mediastínicos de trayecto y calibre normales. Adenopatías paratraqueales inferiores derechas, subcarinales e hiliares de hasta 11 mm. Superficies pleurales y pericardio sin alteraciones. Árbol traqueo-bronquial principal permeable, con engrosamiento parietal bronquial difuso. Pulmones adecuadamente insuflados, sin nódulos sospechosos. Focos de condensación en los segmentos basales de ambos lóbulos inferiores Leve engrosamiento intersticial en zonas en declive, que pudiesen explicarse por el decúbito. Enfisema paraseptal leve y centroacinar moderado de predominio en lóbulos superiores. Esqueleto torácico sin lesiones traumáticas ni infiltrativas evidentes.
IMPRESIÓN: Examen sin evidencias de tromboembolismo pulmonar. Enfisema pulmonar. Focos de condensación en los segmento basales de ambos lóbulos inferiores